Tomografía computada de tórax

Hallazgos:
Examen técnicamente adecuado, con buena opacificación de la arteria pulmonar y sus ramas. No se observan defectos de llene en el árbol arterial pulmonar compatibles con trombos. Tronco de la arteria pulmonar de 23 mm de diámetro. Cámaras cardíacas de tamaño conservado. Relación VD/VI < 1. No se observa derrame pericárdico. Grandes vasos mediastínicos permeables y de calibre normal. Elongación de vasos supraaórticos. Adenopatías paratraqueales inferiores derechas y subcarinal de hasta 11 mm, sin cambios significativos. No se observa derrame pleural ni neumotórax. Árbol traqueo-bronquial principal permeable. Dilatación bronquial difusa. Mayor extensión del compromiso parenquimatosos pulmonar, con predominio actual de las condensaciones, de distribución peribroncovascular, perilobulillares y periféricas, que comprometen gran parte de lóbulos inferiores y, en menor medida, superiores. También han aumentado en extensión las áreas parcheadas de vidrio esmerilado, algunas peribroncovasculares asociadas a engrosamiento septal configurando aspecto de ¨empedrado¨. Resto del estudio sin cambios.

Impresión:
Sin evidencia de tromboembolismo pulmonar. Significativa progresión del compromiso parenquimatoso pulmonar, con mayor extensión y representación del componente condensante. Resto del estudio sin cambios significativos que consignar.